Informe de TC de tórax
Hallazgos: Examen técnicamente adecuado, con buena opacificación de la arteria pulmonar y sus ramas. No se observan defectos de llene en el árbol arterial pulmonar compatibles con trombos. Tronco de la arteria pulmonar de 26 mm de diámetro. Cámaras cardiacas de tamaño conservado, con relación VD/VI < 1. Calcificación del plano valvular aórtico y de arterias coronarias. Grandes vasos mediastínicos permeables. Calcificación parietal aórtica y de vasos supraaórticos. Leve progresión de los extensos focos de condensación, rodeados de opacidades en vidrio esmerilado con engrosamiento septal con patrón en empedrado, de distribución periférica y en menor medida peribroncovascular, de predominio hacia ambos bases. El resto del estudio no presenta variaciones significativas.
Impresión: Examen sin evidencias de tromboembolismo pulmonar. Leve progresión del compromiso pulmonar, compatible con neumonía por COVID-19. Resto sin cambios.